Hallazgos: Árbol tráqueo-bronquial principal permeable. Grandes vasos mediastínicos de trayecto y calibre normal. Nódulos pulmonares sin cambios significativos con respecto a estudios previos, desde Enero de 2011. No se observa derrame pleural. No se observa linfonodos mediastínicos aumentados de tamaño. Corazón de tamaño normal, sin derrame pericárdico.
Impresión: Nódulos pulmonares sin cambios desde el año 2011.